Informe de TC de tórax
Hallazgos: Conglomerado de adenopatías de centro hipodenso mediastínicas e hiliares bilaterales, con mayor compromiso derecho, con extensión subcarinal y compromiso del bronquio y arteria pulmonar para el lóbulo medio y parte del bronquio para el lóbulo inferior. También hay compromiso de las venas pulmonares superior e inferior derechas. Resto del árbol traqueo-bronquial permeable. Extenso engrosamiento septal nodular interlobulillar y del intersticio axial que compromete todo el pulmón derecho. Nódulos pulmonares derechos y focos de condensación de morfología nodular. Atelectasias subsegmentarias en el LM. Derrame pleural leve derecho, sin signos de tabicación. Corazón de tamaño normal, con leve derrame pericárdico. Vasos mediastínicos de calibre y trayecto normales. Lesión hipodensa de 5 mm tiroidea derecha. Adenopatías cervicales inferiores bilaterales de hasta 17 mm. No se observa lesiones óseas infiltrativas. Se observa además dos lesiones sólidas en el tejido subcutáneo dorsales posteriores de 26 y 14 mm.
Impresión diagnóstica: Adenopatías mediastínical e hiliares neoplásicas, con invasión de estructura broncovasculares, asociados a nódulos pulmonares derechos y linfangitis carcinomatosa ipsilateral. Derrame pleural derecho leve. Adenopatías cervicales inferiores. Nódulos subcutáneos dorsales posteriores, metastásicos. Leve derrame pericárdico.